TC DE TÓRAX

DESCRIPCIÓN DE HALLAZGOS:
Vía aérea principal permeable, con engrosamiento de las paredes bronquiales. No se observan focos de condensación ni nódulos sospechosos. Atelectasias subsegmentarias bibasales posteriores. Leve engrosamiento septal liso bilateral, de predominio basal. No se identifica derrame pleural. Corazón aumentado de tamaño en forma global, sin derrame pericárdico. El tronco arteria pulmonar mide 36 mm. Restantes vasos mediastínicos de trayecto y calibre normales. Placas de ateroma calcificadas parietales aórticas y en troncos supraaórticos. No se observa adenopatías mediastínicas. Esqueleto torácico sin lesiones infiltrativas. Encondroma en el 4to arco costal izquierdo, sin cambios. Nódulos renales derechos hipodensos de aspecto quístico, estables. Microlitiasis renal derecha. Atrofia renal izquierda.

IMPRESIÓN DIAGNÓSTICA:
Signos de edema intersticial. Cardiomegalia. Dilatación del tronco de la arteria pulmonar. Ateromatosis aórtica.